Tomografía computada de tórax

Hallazgos:
Masa mediastínica superior retro traqueal y para esofágica derecha de aproximadamente 9 cm en el eje longitudinal, 3,3 de diámetro antero posterior y 5 cm de diámetro transverso. Sus contornos se moldean con las estructuras vasculares y mediastínicas y la tráquea sin provocar gran deformidad de estos. Con el medio de contraste se aprecia un realce heterogéneo y progresivo que en los cortes tardíos se hace prácticamente completo y homogéneo. En su extremo craneal contacta con el borde posterior del lóbulo tiroideo derecho. Su extremo inferior alcanza hasta la región carinal. Las estructuras vasculares y mediastínicas no presentan alteraciones significativas sólo algunas placas calcificadas en las paredes aórticas. No se observa linfonodos mediastínicos aumentados de tamaño. Cámara cardiacas de tamaño normal. Nódulo tiroideo hipodenso de 11 mm de diámetro en el lóbulo derecho. Árbol tráqueo bronquial principal permeable. No se observa foco de condensación. Nódulo sólido de 5 mm de diámetro en el segmento del lóbulo superior derecho.

Impresión:
Masa mediastínica retrotraqueal de aspecto no agresivo que puede corresponder a una lesión de la estirpe angiomatosa. Se sugiere considerar evaluación con Resonancia Magnética.